TC de tórax

Hallazgos:
Se observa contenido hipodenso en el lumen de la arteria del lóbulo superior y de la arteria descendente izquierda determinando una oclusión parcial que también se extiende distalmente en la rama singular y basal antero medial ipsilateral. No hay evidencias de TEP a derecha. Arteria pulmonar y ramas principales permeables y de calibre normal. Corazon de tamaño conservado. No hay derrame pericardio. Campos pulmonares sin imágenes de condensación. No hay derrame pleural.

Impresión:
TEP con compromiso de l arteria descendente izquierda y ramas del lobulo superior, lingula y basal ipsilateral